Hallazgos:
Examen técnicamente adecuado, con buena opacificación de la arteria pulmonar. No se observa defectos de llene en el árbol arterial pulmonar compatibles con trombos. Tronco de la arteria pulmonar mide 20 mm. Cámaras cardíacas de tamaño conservado, con relación VD/VI < 1. Leve derrame pericardico, de menor magnitud que en estudio previo. Aumento de calibre de la aorta ascendente hasta 41 mm. Ateromatosis aórtica calcificada Tráquea y bronquio principal derecho permeables Gran masa neoplásica compromete casi la totalidad del lóbulo superior izquierdo, de mayor tamaño que en estudio previo, con extensión al hilio ipsilateral y al mediastino izquierdo. Esta lesión amputa el bronquio principal, la vena pulmonar superior y la arteria pulmonar izquierdas. Circulación colateral sistémica hacia el pulmón izquierdo. Se ha dicho evidente engrosamiento nodular pleural izquierdo y progresión del derrame pleural ipsilateral, el cual se aprecia con algunos signos de loculación y con leve realce de las hojas pleurales. Derrame pleural laminar derecho. Pulmón derecho sin focos de condensación o nódulos. Enfisema pulmonar centrilobulillar bilateral moderado. Aumento del tamaño y del número de las adenopatías cervicales, hiliares y mediastínicas bilaterales, las cuales a nivel cervical determinan disminución del calibre de la vena yugular interna y han amputado el segmento distal del cayado de la vena ácigos a nivel de la desembocadura. El resto del estudio no ofrece nuevos hallazgos relevantes para consignar.

Impresión:
Examen sin evidencias de tromboembolismo pulmonar. Gran masa pulmonar izquierda neoplásica, con mayor extensión que en estudio previo y progresión de las adenopatías cervicales, hiliares y mediastínicas. Severo derrame pleural izquierdo loculado, con características de exudado e implantes pleurales. Derrame pleural derecho laminar. Leve derrame pericárdico, de menor magnitud que en estudio previo.. Resto sin cambios significativos.